Informe de TC de tórax

Hallazgos:
Árbol traqueo-bronquial principal permeable. Nódulo en vidrio esmerilado en el segmento posterior del lóbulo superior derecho, mide 6 mm, sin cambios significativos respecto estudio previo (imagen 111). Atelectasia subsegmentaria posterior del lóbulo inferior izquierdo. Pequeña hernia diafragmática paracardíaca anterior derecha, con contenido adiposo, sin variaciones significativas respecto a estudio previo, mide aproximadamente 58 x 42 x 47 mm en los diámetros anteroposterior, cefalocaudal y transverso respectivamente. Esta condiciona atelectasias parcial del segmento medial del lóbulo medio. No se observa derrame pleural. Corazón de tamaño normal. No se observa derrame pericárdico. Grandes vasos mediastínicos de trayecto y calibre normales. No se observa linfonodos mediastínicos aumentados de tamaño. Esqueleto torácico sin lesiones infiltrativas.

Impresión:
Nódulo pulmonar en vidrio esmerilado persistente del lóbulo superior derecho, estable en tamaño. Hernia de Morgagni derecha, con contenido adiposo, no complicada, sin cambios.